DESCRIPCIÓN DE HALLAZGOS: Examen técnicamente adecuado, con buena opacificación de la Aorta torácica, arteria pulmonar y sus ramas. No se observan defectos de llene en el árbol arterial pulmonar compatibles con trombos. Tronco de la arteria pulmonar de 19 mm de diámetro. Cámaras cardiacas de tamaño conservado, con relación VD/VI < 1. Ateromatósis cálcica de arteria coronaria descendente anterior. Grandes vasos mediastínicos sin alteraciones. Aorta torácica de calibre y trayecto conservados en todos sus segmentos, con algunas placas ateromatosas parietales mixtas. Sin evidencias de disección o hematoma mural. No se observan linfonodos mediastínicos aumentados de tamaño. Superficies pleurales y pericardio sin alteraciones. Árbol traqueo-bronquial principal permeable, con bronquiectasias cilíndricas en segmentos medial y lateral del lóbulo medio y lingular inferior, asociado a atelectasia en ambos, mayor en la lingula. Opacidades nodulares centrolobulillares en vidrio esmerilado con morfología de árbol en brote en segmento posterior del LSD y lóbulo medio. No se observan nódulos pulmonares mayores de 4mm. Esqueleto torácico sin lesiones de aspecto agresivo. Pectus excavatum.
IMPRESIÓN DIAGNÓSTICA: Opacidades centrolobulillares con morfología de árbol en brote, asociadas a bronquiectasias en língula y LM compatibles con bronquiolitis infecciosa. En el diagnóstico etiológico considerar una enfermedad por micobacteria atípica.